TC DE TÓRAX
HALLAZGOS: Árbol traqueo-bronquial principal permeable. Se observa impactación mucosa en algunos bronquios segmentarios. En región apical derecha se observa lesión subpleural retráctil con calcificaciones, de aspecto secuelar de TBC. Bronquiectasias en el segmento medial del lóbulo medio con algunas lesiones nodulares con centro calcificado de aspecto antiguo. En segmento posterior de lóbulo superior derecho y segmento medial de lóbulo medio se observa nódulos centrolobulillares, con morfología de árbol en brote. Corazón de tamaño normal. Se observan algunos linfonodos mediastínicos e hiliares derecho calcificados, ninguno mayor a 10 mm. Grandes vasos mediastínicos de calibre y trayecto conservados. No se observan lesiones óseas infiltrativas ni traumáticas en esqueleto torácico.
IMPRESIÓN: Proceso fibroso retráctil en el lóbulo superior derecho, compatible con secuelas de TBC. Bronquiectasias en el lóbulo medio. Nódulos centrolobulillares en el lóbulo superior derecho y en lóbulo medio que sugiere una bronquiolitis infecciosa. Se sugiere controlar.